TC de tórax
Hallazgos: Árbol tráqueo-bronquial principal permeable. Grandes vasos mediastínicos de trayecto y calibre normal. Ateromatosis aórtica y de arterias coronarias. No se observan imágenes de condensación. Nódulo de 4 mm en segmento anterior del LSD. Nódulo de 5 mm en segmento lateral del LM. Leve derrame pleural bilateral. No se observa linfonodos mediastínicos aumentados de tamaño. Corazón de tamaño normal. Catéter venoso subclavio derecho con extremo distal en aurícula derecha. Nódulo tiroideo izquierdo
Impresión: Leve derrame pleural bilateral. Nódulos pulmonares de naturaleza indeterminada. Nódulo tiroideo izquierdo Sin evidencias de neumonia